Tomografía computada de tórax

Descripción de hallazgos:
Árbol traqueo-bronquial principal permeable. No se identifica focos de condensación. No se observa nódulos sospechosos. Atelectasias subsegmentarias bibasales. No se identifica derrame pleural ni neumotórax. Leve dilatación de la arteria pulmonar, mide 31 mm. Ateromatosis de la aorta descendente. Los restantes vasos mediastínicos son de calibre y trayecto conservado. Corazón de tamaño conservado. No hay presencia de derrame pericárdico. No se identifican adenopatías mediastínicas. Pequeñas adenopatías axilares izquierdas. Alteración de la densidad ósea, concordante con nefropatía crónica, destaca la erosión de las plataformas vertebrales T7 y T8, sin colecciones líquidas ni aumento volumen de partes blandas adyacentes. Acentuados cambios degenerativos glenohumerales bilaterales, con calcificaciones de partes blandas y aumento de tamaño de la cápsula articular. Catéter yugular izquierdo con extremo distal en vena innominada.

Impresión:
Atelectasias bibasales. Dilatación del tronco arteria pulmonar. Pequeñas adenopatías axilares izquierdas.